Descripción de hallazgos: Alteraciones descritas en exámenes anteriores en relación a síndrome veno lobar congénito, sin cambios. Árbol traqueo-bronquial principal permeable. Banda cicatricial post lobectomía superior izquierda, sin cambios significativos. No se observan imágenes de condensación ni nódulos mayores de 4 mm. Superficies pleurales y pericardio sin alteraciones. Corazón en dextro-posición sin alteraciones. Grandes vasos mediastínicos de trayecto y calibre normaleS. No se observan linfonodos mediastínicos aumentados de tamaño. Esqueleto torácico sin lesiones traumáticas ni infiltrativas evidentes.
Impresión diagnóstica: Examen sin hallazgos sugerentes de recidiva o diseminación a nivel torácico.